TC de tórax
Descripción de hallazgos: Se obtuvo adecuada representación del territorio de arteria pulmonar mediante la inyección de contraste endovenoso. Se observa que el tronco de la arteria pulmonar es de calibre normal. Defectos de llene comprometiendo rama lobar para el lóbulo inferior derecho, la cual se extiende hacia las segmentarias basales y en ramas subsegmentarias a nivel apical del lóbulo superior derecho, y ántero-medial del lóbulo inferior izquierdo. En el parénquima pulmonar no observo áreas de condensación, nódulos ni signos de compromiso intersticial. La aorta torácica es de calibre normal. El corazón de tamaño normal, la relación de diámetro entre el ventrículo derecho y el ventrículo izquierdo es menor a uno. Derrame pericárdico laminar. No observo derrame pleural. Esófago torácico de características normales.
Impresión: Tromboembolismo pulmonar bilateral, mayor a derecha.